Hallazgos: Arbol tráqueo bronquial principal permeable. Enfisema paraseptal y centrolobulillar moderado heterogéneo de predominio hacia segmentos apicales y medios de manera bilateral Escaso retículo intralobulillar de predominio hacia los segmentos basales derechos asociado a la presencia de algunas bronquiectasias y bronquiolectasias por tracción. No se observan imágenes de condensación ni nódulos. Pleura sin alteraciones. Derrame pericárdico leve. Corazón de tamaño conservado. Arco aórtico elongado con presencia de placas ateromatosas, algunas de ellas calcificadas. El resto de los grandes vasos mediastínicos de trayecto y calibre conservado. El tronco de la arteria pulmonar mide 28 mm, la aorta ascendente mide 24 mm. No se identifican linfonodos mayores a 10 mm. No se observan lesiones óseas destructivas.
Impresión diagnóstica: Enfisema pulmonar. Mínimos elementos de fibrosis basales derechos. Derrame pericárdico leve. Ateromatosis Aórtica